TC de tórax
Hallazgos: Vía aérea principal permeable. Pequeño traqueocele en pared posterior del tercio medio de la tráquea. Focos de condensación y vidrio esmerilado en todos los lóbulos pulmonares de predominio peribroncovascular y en lóbulos inferiores. No identifico nódulos sospechosos. No identifico derrame pleural ni neumotórax. Corazón aumentado de tamaño de forma global, destaca dilatación del tracto de salida del ventrículo derecho. No identifico derrame pericárdico significativo. Grandes vasos mediastínicos de trayecto y calibre normales. Adenopatías paratraqueales izquierdas de hasta 12 mm. No identifico lesiones óseas de aspecto agresivo esqueleto torácico.
Impresión: Neumonía multifocal con patrón indeterminado para COVID 19. El diagnóstico diferencial incluye otras neumonías virales y edema pulmonar agudo. Adenopatías paratraqueales izquierdas.